TC de tórax
Hallazgos: Árbol traqueo-bronquial principal permeable. Atelectasia cicatricial con bronquiectasias de los segmentos basales del lóbulo inferior izquierdo. Extensas áreas de relleno alveolar multifocal, bilateral, con mayor compromiso de los lóbulos inferiores, que se extiende hacia el lóbulo superior izquierdo, y otros focos en el segmento posterior del lóbulo superior derecho y en el lóbulo medio, asociado a algunos nódulos centrolobulillares. Con respecto a tomografía precedente existe una significativa progresión de las áreas de relleno alveolar, no se observan lesiones cavitarias. Leve derrame pleural bilateral Leve derrame pericárdico. Corazón de tamaño aumentado. El tronco de la arteria pulmonar mide 30 mm. Grandes vasos mediastínicos de calibre conservado. Placas ateromatosas calcificadas aórticas. Adenopatías paratraqueal derecha y subcarinal de hasta 12 mm. En el esqueleto torácico no se observan lesiones destructivas. Cambios degenerativos dorsolumbares. Imágenes de aspecto quísticas renales bilaterales, el mayor de ellos de hasta 43 mm a izquierda, y otra imagen de aspecto quística de 7 mm en lóbulo hepático derecho.
Impresión: Patrón de relleno alveolar multifocal bilateral, con significativa progresión respecto a tomografía de enero, en su diagnóstico diferencial a considerar neoplasia broncogénica de crecimiento lepídico y neumonía organizada. Adenopatías mediastínicas. Leve derrame pleural bilateral y pericárdico. Atelectasia cicatricial crónica del lóbulo inferior izquierdo. Cardiomegalia. Signos de hipertensión pulmonar. Ateromatosis aórtica.